Tomografía computada de tórax
Hallazgos: Vía aérea principal permeable. Tubo traqueal a 50 mm de la carina. Secreciones en tráquea y bronquio fuente derecho. Atelectasia de gran parte de los lóbulos inferiores. Ha disminuido la atelectasia del lóbulo medio y língula. Pequeñas densidades centrolobulillares en los segmentos posterior del lóbulo superior derecho y apicoposterior de lóbulo superior izquierdo. Derrame pleural bilateral laminar. Grandes vasos mediastínicos de calibre conservado. Calcificaciones parietales aórticas. Corazón de tamaño normal. Calcificaciones coronarias. Derrame pericárdico moderado, con bolsillo anteroinferior de 21 mm de espesor. No se observaron adenopatías. Sonda enteral avanzada a estómago. Catéter yugular derecho con extremo distal en vena cava superior. No se observa lesiones óseas agresivas. Cambios degenerativos vertebrales, con discreta disminución de altura de cuerpos vertebrales dorsales medios e inferiores.
Impresión: Atelectasia de lóbulos inferiores. Algunas densidades centrolobulillares en los lóbulos superiores, de aspecto inflamatorio. Moderado derrame pericárdico. Derrame pleural laminar. Ateromatosis aortocoronaria.